INFORME DE TC DE TÓRAX

HALLAZGOS:
Tráquea y bronquios principales permeables. Persiste de similar tamaño y distribución los nódulos conocidos del segmento anterior del LSD (imagen 159) y los nódulos del basales del LID de 3 mm (imagen 250). Persiste el nódulo en vidrio esmerilado de 9 mm del LSI, sin cambios (imagen 76). Persisten sin variaciones los nódulos parenquimatosos calcificados, menores de 5 mm. No se identifica derrame pleural. Corazón de tamaño normal. Calcificaciones coronarias, stent en ADA y ACD. Pericardio sin alteraciones. Grandes vasos mediastinicos de trayecto y calibre conservados. Ateromatosis aortica y de vasos supraaórticos. No han aparecido adenopatías cervicales, mediastínicas ni axilares. Esqueleto torácico sin lesiones destructivas.

IMPRESIÓN:
Estabilidad de los nódulos bilaterales conocidos. Ateromatosis aortocoronaria.